Tomografía computada de tórax

Descripción de hallazgos:
Árbol traqueo-bronquial principal permeable. No se observa imágenes de condensación. Estabilidad en el número y tamaño de los nódulos sólidos pulmonares bilaterales en el segmentos anterior del lóbulo superior izquierdo (imagen 199), basal posterior del lóbulo inferior izquierdo (imagen 259) y en el segmento basal lateral del lóbulo inferior derecho (imagen 316). No han aparecido otros nódulos. Superficie pleural y pericardio sin alteraciones. Corazón de tamaño normal. Grandes vasos mediastínicos de calibre y trayecto conservados. No se identifica linfonodos mediastínicos aumentado de tamaño. No se identifica lesiones óseas infiltrativas ni destructivas. Reservorio de quimioterapia en región pectoral derecha con catéter con extremo distal en vena cava superior. Presencia de tejido tímico en el mediastino anterior, posiblemente por hiperplasia.

Impresión diagnóstica:
Control de cáncer testicular con estabilidad de los nódulos pulmonares bilaterales.